Informe de TC de tórax

Hallazgos:
Arteria pulmonar alcanza adecuada opacificación, observándose permeable a nivel de su tronco y sus ramas principales, sin evidencias de defectos endoluminales, el diámetro máximo es de 2.5 cm, dentro de límites normales. Resto de vasos mediastínicos de aspecto tomográfico conservado. No se identifican linfonodos mediastínicos mayores a 10 mm. Corazón se observa aumentado de tamaño, a expensas de cavidades izquierdas, principalmente el ventrículo, calcificación aparentemente a nivel del músculo papilar inferior. Campos pulmonares regularmente expandidos, se encuentran parcialmente desplazados por la presencia de derrame pleural, de severa cuantía a derecha y moderada a izquierda. Se observan algunas bandas atelectásicas a nivel del lóbulo medio y de língula a la izquierda, no observo imágenes de relleno alveolar ni tampoco nódulos. También se identifica derrame a nivel de las cisuras derechas en leve cuantía.

Impresión:
Examen negativo para TEP. Derrame pleural bilateral, severo a derecha, moderado a izquierda. Cardiomegalia.